Descripción de hallazgos:
Vía aérea central permeable. Pulmones adecuadamente insuflados, sin imágenes de condensación. Los nódulos pulmonares espiculados que se controlan no muestran cambios significativos respecto a examen previo de septiembre de este año. No se observa derrame pleural ni neumotórax. Vasos mediastínicos de trayecto y calibre normales. Leve ateromatosis aórtica principalmente a nivel del arco. Corazón de tamaño normal. No se observa derrame pericárdico. No se observan linfonodos mediastínicos aumentados de tamaño. El engrosamiento parietal esofágico permanece estable respecto a examen previo.

Impresión:
Nódulos pulmonares en control sin cambios significativos de tamaño respecto a examen previo. Estabilidad del engrosamiento parietal esofágico en control. Ateromatosis aórtica.